Hallazgos: Cáncer de recto operado en 2011, control oncológico. Última tomografía para comparar de mayo de 2018. Hallazgos. Vía aérea principal permeable. No se observa focos de condensación ni nódulos pulmonares. Sin derrame pleural. Aumento de tamaño de la glándula tiroides, destacando un nódulo de realce heterogéneo a izquierda de 34 mm, que se insinúa en el mediastino prevascular. Grandes vasos mediastínicos de calibre normal. Placas de ateroma no calcificadas en el origen de los troncos supraaórticos, sin estenosis significativa. Corazón de tamaño normal. Calcificaciones coronarias. No se observa derrame pericárdico. No se observaron adenopatías. Sin lesiones óseas de carácter agresivo. Incurvación escoliótica de columna dorsolumbar de convexidad derecha.
Impresión diagnóstica: Sin evidencia de diseminación secundaria. Bocio nodular. Ateromatosis coronaria y de troncos supraaórticos.